Hallazgos: Se logra adecuado contraste a nivel de arteria pulmonar y ramas segmentarias. No se observan defectos de llene sugerentes de trombos. Arteria pulmonar a nivel de la bifurcación de calibre normal, mide 29 mm. Cámaras cardiacas de tamaño normal, sin desviación de septo y con relación VD/VI menor a 1. Árbol tráqueo-bronquial principal permeable. Pulmones bien insuflados. No se identifican focos de condensación, vidrio esmerilado ni masas pulmonares. En el segmento posterior del lóbulo inferior derecho se observa un engrosamiento parenquimatoso lineal de aspecto atelectasico secuelar. No se observa derrame pleural. No se observa linfonodos mediastínicos aumentados de tamaño. Grandes vasos mediastínicos de trayecto y calibre normal. Ateromatosis coronaria y del cayado aórtico.
Impresión diagnóstica: Examen negativo para tromboembolismo pulmonar. Engrosamiento pleural basal posterior derecho que podría corresponder a proceso secuelar. Ateromatosis aórtica y coronaria.